TC de tórax
Hallazgos: Examen técnicamente adecuado, con buena opacificación de la arteria pulmonar y sus ramas. No se observan defectos de llene en el árbol arterial pulmonar compatibles con trombos. Tronco de la arteria pulmonar de 31 mm de diámetro lo que podría representar hipertensión pulmonar. Corazón aumentado de tamaño a expensas de ambas aurículas con relación VD/VI < 1. Grandes vasos mediastínicos sin alteraciones. Ateromatosis mixta aórtico coronaria y de grandes vasos mediastínicos. No se observan linfonodos mediastínicos prominentes. Mínimo derrame pleural bilateral y leve derrame pericárdico. Vía aérea principal permeable. Pulmones hipoinsuflados No se identifican focos de condensación ni nódulos mayo de 5 mm de diámetro. Atelectasias lineales basales bilaterales. Algunas opacidades en vidrio esmerilado en los segmentos basales posterior y lateral del lóbulo inferior izquierdo. Fracturas antiguas clavicular izquierda y del aspecto posterolateral de los arcos costales superiores ipsilaterales. No se observan lesiones óseas destructivas ni traumáticas de aspecto reciente. Hernias diafragmáticas posterolaterales bilaterales, con ascenso del tejido adiposo retroperitoneal.
Impresión: Examen sin evidencias de tromboembolismo pulmonar. Cardiomegalia. Leve derrame pericárdico. Mínimo derrame pleural bilateral Ateromatosis aortocoronaria y de grandes vasos mediastínicos. Dilatación de arteria pulmonar, que podría estar en contacto a hipertensión pulmonar. Fractura antigua clavicular y costales superiores. Hernias diafragmáticas posterolaterales bilaterales, sin cambios.